Hallazgos:
Vía aérea central permeable. Pulmones de volumen y arquitectura conservados. Opacidad vidrio esmerilado de 8 mm en lóbulo superior derecho (imagen 70). Nódulo de 3 mm en lóbulo inferior derecho (imagen 179). Nódulo subpleural de 5 mm en lóbulo inferior derecho (imagen 185). Nódulo en vidrio esmerilado del lóbulo inferior derecho (imagen 201) de 5 mm. Nódulo de 3 mm en la língula (imagen 163). Nódulos de menos de 5 mm en el lóbulo inferior izquierdo (imagen 281, 226, 251, 212). Los nódulos descritos no han variado en forma significativa y no observo nuevos nódulos. Tenue foco mal delimitado de aumento de la densidad en vidrio esmerilado basal medial del lóbulo inferior derecho, adyacente a osteofitos vertebrales. No se demostró adenopatías mediastínicas. No se demostró lesiones óseas destructivas.

Impresión diagnóstica:
Múltiples nódulos pulmonares, estables.